Hallazgos:
Tráquea y bronquios permeables, de calibre normal. Pequeños nódulos pulmonares bilaterales, no mayores de 4 mm, sin cambios, al comparar con estudio previo. No se observan focos de condensación ni derrame pleural. Corazón y grandes vasos mediastínicos sin cambios. No se observan linfonodos hiliares o mediastínicos aumentados de tamaño. No se observa adenopatías supraclaviculares o axilares. Aplastamiento del cuerpo vertebral de L1.

Impresión:
Pequeños nódulos pulmonares sin cambios al comparar con estudio anterior. Aplastamiento del cuerpo vertebral de L1.